TC de tórax

Descripción de hallazgos:
Árbol tráqueo-bronquial principal permeable. Grandes vasos mediastínicos de trayecto y calibre normal. Ambos campos pulmonares presentan engrosamiento septal, engrosamiento del intersticio intralobulillar periférico subpleural, y bronquioloectasias por traccion, de distribución preferente periferica. No hay panalización. No se observa derrame pleural. No se observa linfonodos mediastínicos aumentados de tamaño. Corazón de tamaño normal.

Impresión:
Enfermedad pulmonar difusa, con signos de fibrosis, el patrón no es característico de UIP.